Descripción de hallazgos:
Árbol traqueo-bronquial principal permeable. Nódulos sólidos de 4 mm en los segmentos basales posteriores los lóbulos inferiores (imágenes 140 y 150). Enfermedad pulmonar difusa caracterizada por opacidades en vidrio esmerilado de distribución parcheada, bilaterales, de predominio peribroncovascular, sin claro gradiente craneocaudal, asociadas a patrón en mosaico bilateral, con varios lobulillos bilaterales de atrapamiento aéreo, principalmente a derecha. Escasas bronquiectasias por tracción en los lóbulos inferiores. Imagen quística pulmonar aislada pequeña basal posterior izquierda. No se observa panalización. No se observa imágenes de condensación ni neumotórax. No se observa derrame pleural. Pericardio sin alteraciones. Corazón de tamaño normal. Prominencia del tronco de la arteria pulmonar, mide 31 mm de diámetro. Restantes vasos mediastínicos de trayecto y calibre normales. Algunas calcificaciones parietales en la aorta. No se observa linfonodos mediastínicos mayores de 10 mm. Esqueleto torácico sin lesiones traumáticas ni infiltrativas evidentes.

Impresión:
Enfermedad pulmonar difusa inconsistente con UIP. Entre los diagnósticos diferenciales considerar neumonitis por hipersensibilidad. Pequeños nódulos pulmonares en lóbulos inferiores, de carácter inespecífico. Leve dilatación del tronco arteria pulmonar. Ateromatosis aórtica.